DESCRIPCIÓN DE HALLAZGOS:
Árbol traqueo-bronquial principal permeable. Pulmones sin imágenes de condensación ni nódulos sospechosos. No se observa derrame pleural. Corazón de tamaño normal. Pericardio sin alteraciones. Grandes vasos mediastínicos de trayecto y calibre normales. Ateromatosis marginal de la raíz aórtica. No se observa linfonodos mediastínicos aumentados de tamaño. Pequeño linfonodo calcificado, supraclavicular izquierdo, que corresponde al nódulo visualizado en radiografía. Cambios degenerativos multisegmentarios de la columna dorsal, sin evidencia de lesiones traumáticas ni destructivas. Hernia hiatal por deslizamiento.

IMPRESIÓN:
Hernia hiatal.